TC DE TÓRAX

DESCRIPCIÓN DE HALLAZGOS:
Tráquea y bronquios principales permeables. Engrosamiento de las paredes de los bronquios segmentarios y subsegmentarios de los lóbulos inferiores, con tapones mucosos extensos. No se observa focos de condensación ni nódulos pulmonares sospechosos. No se identifica derrame pleural. Grandes vasos del mediastino calibre conservado. Escasas calcificaciones parietales aórticas. Corazón de tamaño normal. No se identifica adenopatías mediastínicas, hiliares ni axilares. Esqueleto torácico sin lesiones destructivas.

IMPRESIÓN:
Signos inflamatorios bronquiales de los lóbulos inferiores. Dado los antecedentes, se sugiere descartar ABPA.